Hallazgos:
Árbol tráqueo-bronquial principal permeable. Pulmones adecuadamente insuflados, sin imágenes de condensación ni nódulos. Superficies pleurales y pericardio sin alteraciones. Corazón de tamaño normal. Grandes vasos mediastínicos de trayecto y calibre normales. Tronco de la arteria pulmonar de 26 mm de diámetro. No se observa linfonodos mediastínicos aumentados de tamaño. Linfonodo calcificado axilar izquierdo. Esqueleto torácico sin lesiones destructivas. Pequeños nódulos hipodensos tiroideos bilaterales.

Impresión diagnóstica:
Sin evidencia de diseminación o recidiva en el tórax de primario conocido. Pequeños nódulos tiroideos bilaterales,